Hallazgos:
Árbol traqueo-bronquial principal permeable. Cambios quirúrgicos de lobectomía inferior derecha. Persiste sin cambios pequeño nódulo subpleural de 3 mm en segmento ápicoposterior del lóbulo superior izquierdo (imagen 98). No se observan otros nódulos pulmonares. Pulmones sin imágenes de condensación. No se observa derrame pleural. Corazón de tamaño normal. Pericardio sin alteraciones. Grandes vasos mediastínicos de trayecto y calibre normales. No se observa linfonodos mediastínicos aumentados de tamaño. No se observa lesiones óseas infiltrativas. Reservorio de quimioterapia en hemitórax izquierdo con extremo del catéter en vena cava superior. Pequeña hernia hiatal por deslizamiento.

Impresión:
Examen sin evidencias de recidiva torácica.